ANTECEDENTES: Obs síndrome aórtico agudo.
HALLAZGOS: Aorta torácica y abdominal de calibre conservado sin imágenes de hematoma, disección o úlcera penetrante. Troncos supraaórticos permeables y calibre conservado. Troncos abdominales normales. Arteria pulmonar de calibre conservado. Corazón de tamaño normal. Parénquima pulmonar y pleura normal. Linfonodos hiliares y mediastínicos de tamaño normal. Estructura ósea sin lesiones.
IMPRESIÓN: Examen sin evidencias de enfermedad aórtica aguda.